Descripción de hallazgos:
Árbol traqueo-bronquial principal permeable. Traqueocele posterolateral derecho. No se observan imágenes de condensación ni nódulos de aspecto sospechoso. Superficies pleurales y pericardio sin alteraciones. Corazón de tamaño normal. Grandes vasos mediastínicos de trayecto y calibre normales. Tronco de la arteria pulmonar mide 29 mm. No se observan linfonodos mediastínicos aumentados de tamaño. Tiroides aumentada de tamaño asociada a dos nódulos, de 21 mm a derecha y 10 mm a izquierda. Esqueleto torácico sin lesiones de aspecto agresivo.

Impresión:
Estudio sin evidencias de diseminación intratorácica. Bocio nodular.